TC de tórax
Descripción de hallazgos: Tráquea y bronquios principales permeables, de calibre normal. Parénquima pulmonar de estructura normal sin focos de condensación. En la lingula se identifica un nódulo de aspecto sólido de 18 x 14 mm de diámetro . Pequeños nodulos pulmonares calcificados de aspecto benigno. No se observa derrame pleural. Grandes vasos de tamaño y trayecto normal. La aorta ascendente mide 36 mm y la descendente 32 mm. El tronco de la arteria pulmonar mide 31 mm de diámetro. Corazón de tamaño normal. Pericardio sin alteraciones. No se observa linfonodos mediastínicos, hiliares, parietales aumentados de tamaño. Esqueleto torácico sin alteraciones.
Impresión: Nódulo pulmonar sólidos en la língula compatible con implante secundario.